Hallazgos: Examen técnicamente adecuado, con buena opacificación de la arteria pulmonar y sus ramas. No se observan defectos de llene en el árbol arterial pulmonar compatibles con trombos. Tronco de la arteria pulmonar de 32 mm de diámetro. Relación VD/VI mayor a 1. Grandes vasos mediastínicos de trayecto y calibre conservados. Discreta ateromatosis calcificada aortocoronaria. No se observan linfonodos mediastínicos aumentados de tamaño. Superficies pleurales y pericardio sin alteraciones. Árbol traqueo-bronquial principal permeable. No se observa dilatación de arterias bronquiales. Atelectasias subsegmentarias lineales en ambos lóbulos inferiores. No se observan imágenes de condensación ni nódulos sospechosos. Discreta depresión de las plataformas vertebrales superiores de L1 y L2, que puede corresponder a fracturas por aplastamiento.
Impresión: Examen sin evidencias de tromboembolismo pulmonar. Leve dilatación de la arteria pulmonar y VD Leve ateromatosis aortocoronaria.